TC de tórax
Hallazgos: Árbol tráqueo-bronquial principal permeable. Pulmones bien insuflados, sin imágenes de condensación. Grandes vasos mediastínicos de trayecto y calibre normal. Ha aparecido leve derrame pleural bilateral mayor a izquierda. No se observa derrame pericárdico. No se observa linfonodos mediastínicos mayores de 10 mm, linfonodo subaórtico de 9 mm que en estudio previo medía 6 mm Corazón de tamaño normal. Esqueleto óseo sin lesiones destructivas ni infiltrativas.
Impresión: Leve derrame pleural.